Tomografía computada de tórax
Hallazgos: Vía aérea principal de calibre conservado, permeable, con algunas secreciones en la tráquea. Opacidades en vidrio esmerilado confluentes, de predominio periférico, que comprometen los lóbulos inferiores y, en menor medida, el segmento posterior del lóbulo superior derecho. No se observa focos de condensación delimitados. Leve engrosamiento del intersticio axial. No se observa derrame pleural. No se observa linfonodos mediastínicos mayores de 10 mm. Corazón de tamaño normal. Líquido laminar pericárdico. Calcificaciones coronarias izquierdas. Estructuras óseas visibles, sin lesiones destructivas ni traumáticas. Prótesis mamarias bilaterales. Catéter reservorio pectoral derecho y catéter venoso yugular izquierdo con extremos distales en vena cava superior. Aumento de densidad del tejido adiposo del mediastino y de la pared torácica inferior compatible con edema.
Impresión: Vidrio esmerilado bilateral, que puede ser de origen inflamatorio - infeccioso. Ateromatosis coronaria.